TC de tórax
Descripción de hallazgos: Árbol traqueo bronquial principal permeable. No se observa focos de condensación ni nódulos sospechosos. Superficie pleural sin alteraciones. Corazón de tamaño normal. No se observa derrame pericárdico. Grandes vasos mediastínicos de calibre y trayecto normales. No se observa linfonodos mediastínicos aumentados de tamaño. Esqueleto torácico sin lesiones infiltrativas evidentes. Pequeñas imágenes nodulares hipodensas en el lóbulo tiroideo derecho.
Impresión: Examen sin hallazgos de significado patológico.